Informe de TC de tórax

Hallazgos:
Árbol tráqueo bronquial principal permeable. Atelectasia y bronquiolectasias por tracción en la región medial del lóbulo superior y del segmento superior del lóbulo inferior a izquierda. Engrosamiento septal y atenuación en vidrio esmerilado en el segmentos anterior y lingular del lóbulo superior izquierdo. Focos parchados de relleno alveolar y vidrio esmerilado en lóbulo medio y segmentos basales medial y anterior del lóbulo inferior derecho. Tenues densidades micronodulares centrolobulillares periféricas en los lóbulos inferiores. Leve engrosamiento septal bilateral. Patrón de atenuación en mosaico, con áreas de atrapamiento aéreo, que muestran disminución del calibre de los vasos. Nódulo pulmonar de 5 mm en el segmento medial del lóbulo medio (imagen 181 serie I) y nódulo de 3 mm en el segmento anterior del lóbulo superior derecho (imagen 82 serie I). Nódulo de 4 mm en segmento apical de lóbulo superior derecho (imagen 61). Superficies pleurales sin alteraciones. No se observa derrame. Corazón de tamaño normal. Leve derrame pericárdico. Grandes vasos mediastínicos de calibre y trayecto conservado. Ateromatosis aorto-coronaria. No se observa linfonodos mediastínicos, axilares ni supraclaviculares mayores de 10 mm. No se observan lesiones óseas destructivas en el esqueleto torácico. Engrosamiento y aumento de atenuación de las partes blandas de la región pectoral izquierda.

Impresión diagnóstica:
Focos parchados de relleno alveolar y vidrio esmerilado en lóbulo medio y lóbulo inferior derecho, de aspecto inflamatorio. Signos de enfermedad de la vía aérea pequeña. Cambios de aspecto post-actínico pulmonares izquierdos. Pequeños nódulos pulmonares derechos, de naturaleza indeterminada. Leve derrame pericárdico. Ateromatosis calcificada aorto-coronaria.